INFORME DE TC DE TÓRAX
HALLAZGOS: Árbol traqueobronquial principal permeable, no hay bronquiectasias. Parénquima pulmonar de volumen conservado, no observo signos de enfermedad pulmonar intersticial. No observo nódulos sospechosos. La superficie pleural y pericardio no muestran alteraciones. Corazón y vasos mediastínicos de calibre y configuración normal, como variante de la arteria vertebral izquierda nace directo del arco aórtico. No hay lesiones óseas destructivas.
IMPRESIÓN DIAGNÓSTICA: Sin hallazgos patológicos.